Tomografía computada de tórax
Hallazgos: Tráquea y bronquios de calibre normal, permeables. No se observa lesiones nodulares pulmonares ni áreas de condensación. No hay evidencias de derrame pleural. Corazón de tamaño y configuración normales. Arteria pulmonar de calibre normal. Aorta de calibre normal. No se han agregado adenopatías mediastínicas ni axilares. No se observa lesiones óseas.
Impresión diagnóstica: Examen sin evidencias de compromiso metastásico por su enfermedad base.